Informe de TC de tórax

Hallazgos:
Tráquea y bronquios permeables. Leve engrosamiento de paredes bronquiales. Bandas parenquimatosas en basales bilaterales que corresponden a bandas cicatriciales o atelectasias subsegmentarias. No se observan focos de condensación o nódulos mayores de 4 mm. Superficies pleurales normales. Aorta torácica y arteria pulmonar de calibre conservado. Extensas calcificaciones en la pared aórtica y en arterias coronarias. Corazón aumentado de tamaño a expensas de las cavidades izquierdas. Prótesis valvular aórtica. Electrodos marcapasos en aurícula y VD. Linfonodos hiliares y mediastínicos de tamaño normal. Estructura ósea sin lesiones destructivas o infiltrativas.

Impresión:
Examen sin hallazgos sugerentes de enfermedad intersticial actual.